Hallazgos:
Vía aérea principal permeable. Pequeña imagen nodular menor de 2 mm. en la pared de la tráquea, que pudiera corresponder a secreciones. No se observa focos de condensación. Algunas imágenes quísticas pulmonares bilaterales, posiblemente quistes enfisematosos, la mayor de 20 mm. en la língula. No se observa derrame pleural ni neumotórax. Grandes vasos mediastínicos de calibre conservado. Corazón de tamaño normal. Linfonodos mediastínicos de tamaño normal.

Impresión:
Examen sin hallazgos significativos.